Descripción de hallazgos:
Vía aérea principal permeable. No se observan focos de condensación. Persisten leves cambios cicatriciales en el lóbulo superior derecho con un granuloma calcificado a este nivel. Han aparecido imágenes de ocupación del espacio aéreo en el lóbulo superior izquierdo, con leve retracción y dilatación bronquial asociada. En esta misma zona algo hacía anterior se observa un nódulo sólido de 9 mm con tenue vidrio esmerilado adyacente y un pequeño foco ocupación alveolar periférico. Pequeñas bronquiectasias en el segmento ápico - posterior del lóbulo superior izquierdo, aparentemente por tracción. Nódulo de 8 mm en el segmento basal posterior del lóbulo inferior izquierdo, de aspecto sólido, con vidrio esmerilado adyacente. No se observa derrame ni engrosamientos pleurales. Corazón de tamaño normal. Leve derrame pericárdico. Grandes vasos del mediastino de calibre normal. Ateromatosis aórtica cálcica. Ateromatosis coronaria. No se observan adenopatías mediastínicas. No se observan lesiones óseas destructivas. Hay discreta zona de enfisema paraseptal en el segmento anterior del lóbulo superior izquierdo.

Impresión diagnóstica:
Focos de relleno alveolar en el lóbulo superior izquierdo con dilatación de la vía aérea y nódulos asociados. Sus características sugieren un compromiso infeccioso, entre los cuales cabe mencionar una TBC. Una enfermedad neoplásica parece menos probable. Resto del estudio sin variaciones.